TOMOGRAFÍA COMPUTADA DE TÓRAX

HALLAZGOS:
Vía aérea central permeable. Leve dilatación bronquial en los lóbulos inferiores, mayor a derecha. No se observa focos de condensación. Nódulos pulmonares sólidos subpleural de 9 mm y otro periférico de 6 mm en la língula, sin cambios. No han aparecido nuevos nódulos pulmonares. No se observa derrame pleural ni pericárdico Grandes vasos mediastínicos de calibre normal. Corazón de tamaño normal. Linfonodos mediastínicos de tamaño conservado. Esqueleto torácico sin lesiones destructivas evidentes. Glándula tiroides heterogénea y con nódulos bilaterales. Incidentalmente en cortes visibles del abdomen se observa un gran cálculo coraliforme derecho de 17 mm que determina leve hidronefrosis y otros dos pequeños cálculos puntiformes, uno a derecha y otro a izquierda.

IMPRESIÓN:
Nódulos pulmonares en la língula, sin cambios. Bronquiectasias cilíndricas aisladas en los lóbulos inferiores. Bocio nodular. Nefrolitiasis bilateral, con un gran cálculo derecho coraliforme asociado a hidronefrosis.